INFORME DE TC DE TÓRAX
DESCRIPCIÓN DE HALLAZGOS: Grandes vasos mediastínicos de trayecto y calibre normal. Árbol tráqueo-bronquial principal permeable. Se observan bronquiectasias a nivel de segmentos posterior y laterales basales de ambos lóbulos inferiores. Pulmones bien insuflados. Persisten las lesiones quísticas residuales pulmonares, la mayoría de paredes mas finas en comparación con examen previo. Algunos han aumentado de tamaño probablemente por atrapamiento aéreo por mecanismo de válvula (neumatocele). Persiten tambien algunas lesiones nodulares, una de ellas en el lobulo superior de 1 cm de diámetro y otra en el lobulo inferior derecho de 1,5 cm de diámetro. No se han agregado nuevas lesiones, ni han aparecido focos de condensación. Pequeño nódulo calcificado de 2,7mm en segmento lateral del lóbulo medio. No se observa derrame pleural ni neumotórax No se observa enfisema subcutáneo Se observa linfonodo mediastínicos pretraqueal de 11mm de diámetro sin variaciones, Corazón de tamaño normal. Estructura ósea sin alteraciones
IMPRESIÓN: Control de aspergillosis pulmonar con formación de quistes residuales.